TC de tórax
Antecedentes: Examen preoperatorio. Prótesis aórtica disfuncionante.
Descripción de hallazgos: Tráquea y bronquios permeables. No se observan focos de condensación ni nódulos sospechosos. Engrosamiento de septos interlobulillares en la regiones basales y leve de las cisuras compatible con edema intersticial. Derrame pleural marginal derecho. Dilatación de aorta ascendente, mide 42 mm. El cayado aórtico, mide 36 mm en la aorta descendente proximal 31 mm. Prótesis valvular aórtica, con calcificaciones. Calcificaciones en arterias coronarias. Aumento de calibre del tronco de la arteria pulmonar, mide 46 mm. Corazón aumentado de tamaño a expensas de cavidades izquierdas. Leve derrame pericárdico. No se observan adenopatías hiliares o mediastínicas. Suturas metálicas esternales. La suturas superiores se ubican a 7 mm en la pared aórtica. Las del cuerpo esternal no contactan con la superficie cardíaca.
Impresión diagnóstica: Signos de edema pulmonar intersticial. Derrame pleural derecho marginal. Dilatación de aorta ascendente. Cardiomegalia. Dilatación de la arteria pulmonar. Leve derrame pericárdico.